Tomografía computada de tórax

Hallazgos:
Adecuado contraste de arteria pulmonar y ramas principales. Defectos de llene en las ramas arteriales para los segmentos medial del lóbulo medio, basal posterior del lóbulo inferior derecho y basal lateral del lóbulo inferior izquierdo, compatible con trombos. El tronco de la arteria pulmonar mide aproximadamente 31 mm. Corazón globalmente aumentado de tamaño, con dilatación del ventrículo izquierdo y ambas aurículas y una relación VD/VI menor de 1. Extensas calcificaciones en el plano valvular aórtico. Tenues calcificaciones en el plano valvular mitral. Imagen densa en el lumen del ventrículo izquierdo, inespecífica. Calcificaciones en arterias coronarias. Aorta torácica de calibre normal, con placa de ateroma parietales parcialmente calcificadas. Linfonodos mediastínicos de tamaño normal. Linfonodo cervical inferior izquierdo de 15 mm. Focos de condensación nodulares de densidad heterogénea en la periferia del lóbulo inferior derecho, asociadas a áreas de opacidades en vidrio esmerilado y en “empedrado” en el mismo lóbulo. Tenue vidrio esmerilado pulmonar bilateral de predominio central, asociado a engrosamiento septal y del intersticio axial bilateral. Vía aérea principal permeable. Moderado derrame pleural derecho.

Impresión:
Tromboembolismo pulmonar multisegmentario bilateral sin signos de sobrecarga ventricular derecha. Focos de condensación heterogéneos en el lóbulo inferior derecho compatibles con infartos pulmonares y áreas en vidrio esmerilado que pueden corresponder a áreas de hemorragia alveolar. Signos de edema pulmonar. Cardiomegalia, con crecimiento de ventrículo izquierdo y ambas aurículas. Aumento de calibre del tronco de la arteria pulmonar. Ateromatosis cálcica aórtica y de arterias coronarias. Signos de valvulopatía aórtica y mitral.